TC de tórax

Hallazgos:
Examen limitado por artefactos de movimiento. Se logra adecuada opacificación de la arteria pulmonar, la cual presenta calibre normal a nivel de su rama principal. No se observan defectos de llene endoluminales sugerentes de trombo. Arbol traqueobronquial principal permeable. Pulmones hipoinsuflados. No se observan focos de condensación pulmonar. Leve derrame pleural a izquierda. No hay signos de neumotórax. Grandes vasos mediastínicos de configuración habitual. Abundantes placas calcificadas en las paredes aorticas y ramas supraaórticas, particularmente arteria subclavia izquierda. No se observan linfonodos mediastínicos aumentados de tamaño. Corazón aumentado de tamaño, fundamentalmente a expensas de cámaras derechas, con una relación ventrículo derecho-ventrículo izquierdo mayor a 1. Moderado derrame pericárdico. Calcificaciones en arterias coronarias. Incidentalmente en los segmentos explorados del abdomen se observa una imagen nodular de 12 mm en la glándula suprarrenal derecha y algunas imágenes redondeadas, hipodensas en el bazo, la mayor de ellas de aproximadamente 15 mm. Imagen densa en el lecho vesicular, que puede corresponder a una vesícula en porcelana. Leve cantidad de líquido libre en hemiabdomen superior.

Impresión:
Examen negativo para tromboembolismo pulmonar. Cardiomegalia con signos de sobrecarga ventricular derecha y leve derrame pericárdico. Leve derrame pleural a izquierda. Los hallazgos descritos a nivel del abdomen se sugiere estudiarlos dirigidamente con tomografía computada de abdomen en caso de considerarse pertinente.